TC de tórax

Hallazgos:
Examen técnicamente adecuado, con buena opacificación de la arteria pulmonar y sus ramas. No se observan defectos de llene en el árbol arterial pulmonar compatibles con trombos. Tronco de la arteria pulmonar de 25 mm de diámetro. Cámaras cardiacas de tamaño conservado, con relación VD/VI < 1. Ateromatosis aortocoronaria y de vasos supraaórticos. Cambios postquirúrgicos de cirugía de revascularización coronaria Grandes vasos mediastínicos sin alteraciones. No se observan linfonodos mediastínicos aumentados de tamaño. Superficies pleurales y pericardio sin alteraciones. Árbol traqueo-bronquial principal permeable. Persiste sin cambios significativos el retículo bilateral de distribución subpleural y de predominio basal, asociado opacidades en esmerilado y bronquioloectasias por tracción de similar distribución. No se observa panalización. No se identifican nódulos sospechosos. Esqueleto torácico sin lesiones aspecto agresivo. Colecistolitiasis.

Impresión diagnóstica:
Examen sin evidencias de tromboembolismo pulmonar. Resto del estudio sin variaciones significativas.